Hallazgos:
Tráquea y bronquios principales permeables, de calibre conservado. Campos pulmonares bien insuflados. Parénquima pulmonar sin imágenes de condensación ni nódulos pulmonares. Grandes vasos mediastínicos de trayecto y calibre conservado. El tronco de la arteria pulmonar mide 28 mm, la aorta ascendente 33 mm y la aorta descendente 23 mm respectivamente. No se observan linfonodos mediastínicos ni hiliares aumentados de tamaño. Corazón de tamaño normal. Pericardio sin alteraciones. No se observa derrame pleural. Tiroides de tamaño normal, con nódulo hipodenso en su espesor hacia el aspecto posterior del lóbulo izquierdo, de hasta 6 mm. Esqueleto óseo torácico sin alteraciones. Cambios post quirúrgicos en la región mamaria y axilar izquierda caracterizados por la presencia de mayor densidad de la grasa asociado a bandas fibrosas retráctiles con retracción de la piel. No se observan colecciones en sitio quirúrgico. En relación a dicha área, hacia medial se identifica un linfonodo axilar de 10 mm, de morfología conservada.

Impresión:
Examen sin evidencias de compromiso secundario intratorácico de la neoplasia tratada. Cambios post quirúrgicos en la región axilar y mamaria izquierda, según lo descrito. Linfonodo axilar izquierdo levemente aumentado de tamaño. Nódulo tiroideo izquierdo.